TC DE TÓRAX
HALLAZGOS: Vía aérea principal permeable. Focos de condensación y opacidades en vidrio esmerilado periféricos bilaterales, algunos de morfología redondeada, que comprometen todos los lóbulos pulmonares, con discreto predominio en los lóbulos inferiores. No se observa derrame pleural ni neumotórax. Leve dilatación del tronco de la arteria pulmonar, mide 31 mm. Resto de los grandes vasos mediastínicos de calibre normal. Ateromatosis aórtica. Corazón de tamaño normal. No se observa derrame pericárdico. No se identifican adenopatías. No se aprecian lesiones óseas de carácter agresivo. Esteatosis hepática. Clips quirúrgicos en el lecho vesicular.
IMPRESIÓN DIAGNÓSTICA: Neumonía multifocal, con patrón altamente sugerente de COVID-19. Leve dilatación del tronco de la arteria pulmonar, inespecífico. Ateromatosis aórtica. Esteatosis hepática.